TC de tórax

Hallazgos:
Tráquea y bronquios principales permeables. Leve engrosamiento de las paredes bronquiales en ambos lóbulos inferiores. Bandas atelectásicas subsegmentarias que comprometen el lóbulo medio y ambos lóbulos inferiores, con mayor compromiso del lóbulo inferior derecho. No se observan nódulos de aspecto sospechoso. No se observa derrame pleural. El tronco de la arteria pulmonar mide 33 mm. Restantes vasos mediastínicos de trayecto y calibre habitual. Ateromatosis calcificada aórtica y de vasos supraaórticos. Corazón de tamaño normal, con mínima cantidad de líquido pericárdico, algo menor que en estudio previo. Extensas calcificaciones coronarias. No se observan linfonodos mediastínicos mayores a 10 mm. Estructura ósea sin lesiones de aspecto agresivo.

Impresión diagnóstica:
Atelectasias subsegmentarias del lóbulo medio y ambos lóbulos inferiores, mayor a derecha. Dilatación del tronco de la arteria pulmonar. Ateromatosis aortocoronaria y de vasos supraaórticos.